TC de tórax
Descripción de hallazgos: Árbol traqueo-bronquial principal permeable. Han aparecido pequeñas opacidades nodulares y focos en vidrio esmerilado en segmento basal posterior del LII y en la língula. No se observa imágenes de condensación. Dos opacidades nodulares en vidrio esmerilado de 9 mm en el segmento apicoposterior del LSI (imagen 61) y de 6 mm en el segmento apical del LSD (imagen 70), persisten sin cambios. Superficies pleurales y pericardio sin alteraciones. Corazón de tamaño normal. Cambios postquirúrgicos de cirugía de revascularización miocárdica, con puentes Ao - Cx, Ao - CD y LIMA - DA. Grandes vasos mediastínicos de trayecto y calibre normales. No se identifican linfonodos mediastínicos mayores de de 10 mm. Linfonodo paratraqueal inferior derecho de 9mm, sin cambios. Cambios postquirúrgicos en mama y región axilar derechas, donde ya no se observa la lesión nodular del estudio previo ni la presencia de adenopatías axilares. En control actual identifica engrosamiento del plano dermo-epidérmico de la región mamaria derecha y axilar ipsilateral. Alambres de esternotomía continuos. No se observa lesiones óseas traumáticas ni infiltrativas evidentes en el esqueleto torácico
Impresión diagnóstica: Pequeñas opacidades nodulares y focos en vidrio esmerilado en LII y língula, de aspecto inflamatorio-infeccioso. Se sugiere controlar. Nódulos sub sólidos persistentes en ambos lóbulos superiores, de naturaleza indeterminada, estables. Cambios inflamatorios del plano dermo-epidérmico en regiones mamaria y axilar derechos, posiblemente en contexto postquirúrgico.